Tomografía computada de tórax

Descripción de hallazgos:
Tráquea y bronquios principales permeables. Tubo traqueal a 2.7 cm de la carina. Condensación en ambos lóbulo inferiores que comprometen principalmente los segmentos basales asociado a broncograma aéreo. Granuloma calcificado en el lóbulo inferior izquierdo. Leve derrame pleural bilateral, sin signos de loculación. Grandes vasos de configuración y calibre conservado. Corazón de tamaño normal. No se observa linfonodos hiliares o mediastínicos aumentados de tamaño. Sonda enteral avanzada hasta el fondo gástrico.

Impresión:
Condensación de ambos lóbulos inferiores, asociado a leve derrame pleural.